Descripción de hallazgos: Examen técnicamente adecuado, con buena opacificación de la arteria pulmonar y sus ramas. No se observan defectos de llene endovasculares en el árbol arterial pulmonar compatibles con trombos. Tronco de la arteria pulmonar de 27 mm de diámetro. Relación VD/VI < 1. Aorta de calibre conservado. Placas ateromatosas de la pared aórtica y de vasos supraaórticos. No se observan linfonodos mediastínicos aumentados de tamaño. Corazón de tamaño normal. Pericardio sin alteraciones. Árbol traqueo-bronquial principal permeable. Persiste el engrosamiento bronquial difuso, asociado a bronquiectasias cilíndricas y varicosas bilaterales. Opacidades centrolobulillares de distribución difusa, periféricas, algunas en configuración en árbol en brote, de discreta menor cuantía que en examen previo. Atelectasia apical izquierda, sin cambios. Derrame pleural bilateral leve, de mayor cuantía que el examen anterior, asociado a atelectasias pasivas de los segmentos basales posteriores de los lóbulos inferiores. Esqueleto torácico sin lesiones destructivas. Nódulo tiroideo derecho sin cambios. Pequeña hernia hiatal y signos de edema parietal del esófago distal, inespecífico.
Impresión: Examen sin evidencias de tromboembolismo pulmonar. Enfermedad de la vía aérea, con discreta disminución de los signos inflamatorios bronquiales. Derrame pleural bilateral, con leve aumento respecto al examen anterior. Resto sin cambios significativos.